DESCRIPCIÓN DE HALLAZGOS: Aorta torácica de calibre y trayecto conservados en todos sus segmentos, sin signos de disección, hematomas murales, dilataciones aneurismáticas ni trombosis, con algunas placas ateromatosas calcificadas en el arco y placas hipodensas en aorta descendente. Orígenes de troncos supraaórticos permeables. Como variante, la arteria vertebral izquierda nace del arco aórtico. Medidas de la aorta: Segmento Medida (mm) Anillo valvular aórtico 22 Porción sinusal 28 Unión sino-tubular 22 Aorta ascendente proximal 25 Aorta ascendente distal 31 Arco aórtico transverso 21 Arco aórtico distal 22 Aorta descendente 21 Tronco de la arteria pulmonar de 23 mm de diámetro. Corazón de tamaño normal. Placas ateromatosas calcificadas en arterias coronarias. Adelgazamiento de la pared de la región apical del ventrículo izquierdo, con una imagen lineal hipodensa subendocárdica que persiste en todas las fases. Linfonodos mediastínicos de tamaño normal. Superficies pleurales y pericardio sin alteraciones. Árbol traqueo-bronquial principal permeable. Pulmones sin imágenes de condensación, con leve a moderado enfisema centrolobulillar y paraseptal bilateral de predominio apical. Nódulo sólido de 12 mm con una calcificación gruesa central, en el segmento basal posterior del LII. Esqueleto torácico sin lesiones de aspecto agresivo.
IMPRESIÓN: Ateromatosis aórtica y coronaria. Enfisema pulmonar. Secuela isquémica en región apical del ventrículo izquierdo. Nódulo pulmonar izquierdo de aspecto no agresivo.